Descripción de hallazgos: Árbol tráqueo-bronquial principal permeable. Grandes vasos mediastínicos de trayecto y calibre normal. Imagen lentiforme de densidad líquida periférica basal posterior de 7 x 4,5 cm en eje axial y 7.6 cm cráneo-caudal que desplaza el parénquima pulmonar provocando atelectasia pasiva de éste, con aumento del grosor y realce de la pleura parietal adyacente. Pequeño derrame encapsulado en la cisura mayor derecha. Banda atelectasica subsegmentaria basal del LII asociada a una condensación de base pleural No se observa linfonodos mediastínicos aumentados de tamaño. Corazón de tamaño normal.
Impresión diagnóstica: La imagen descrita en hemitórax derecho impresiona corresponder a una colección pleural. Pequeño foco de condensación periférico basal posterior izquierdo. Derrame en cisura mayor derecha.